INFORME DE TC DE TÓRAX
HALLAZGOS: Árbol traqueo bronquial principal permeable. Engrosamiento difuso de las paredes bronquiales. Algunas secreciones en bronquios principales. No observo focos de condensación. Ha aparecido una pequeña zona de vidrio esmerilado en el segmento basal medial del lóbulo inferior derecho. Nódulo paracisural poligonal del segmento lateral del lóbulo medio sin cambios, con aspecto de linfonodo intrapulmonar. Pequeños nódulos pulmonares bilaterales calcificados, benignos. Nódulo de 3 mm en el segmento posterior del lóbulo superior derecho, sin cambios (imagen 78). No se observa nódulos de morfología sospechosa. Enfisema centrolobulillar moderado y paraseptal substancial de predominio en lóbulos superiores, sin cambios. Superficies pleurales y pericárdica sin alteraciones. Corazón de tamaño normal. Grandes vasos mediastínicos de trayecto conservado. Ateromatosis aórtica calcificada. No observo linfonodos mediastínicos aumentados de tamaño. Esqueleto torácico sin lesiones traumáticas ni destructivas. Espondilosis y osteocondrosis dorsal. Pequeñas lesiones focales hepáticas hipodensas y en el riñón izquierdo con aspecto quístico, sin cambios.
IMPRESIÓN: Aparición de área focal de vidrio esmerilado en el lóbulo inferior derecho, inespecífica, pudiera ser de origen inflamatorio. Enfisema pulmonar. Ateromatosis aórtica.